TC de tórax

Hallazgos:
Árbol traqueo-bronquial principal permeable. No se observan focos de condensación. Persisten los pequeños nódulos de hasta 2 mm en el lóbulo medio, sin variaciones significativas desde 2017. No han aparecido nódulos nuevos. Superficies pleurales y pericardio sin alteraciones. Corazón de tamaño normal. Grandes vasos mediastínicos de calibre y trayecto conservado. No se observa adenopatías. Bocio difuso. Esqueleto torácico sin lesiones de aspecto agresivo ni infiltrativo..

Impresión diagnóstica:
Estudio sin evidencias de diseminación torácica. Resto sin cambios.